DESCRIPCIÓN DE HALLAZGOS:
Examen limitado por artefacto de movimiento. En estas condiciones: Vía aérea principal permeable. Atelectasias subsegmentarias bibasales. No se identifican imágenes de condensación ni nódulos pulmonares mayores de 5 mm. No se aprecia derrame pleural. Corazón de tamaño normal. Pericardio sin alteraciones. Grandes vasos mediastínicos de calibre normal. Placas marginales aórticas calcificadas. No se observan linfonodos mediastínicos aumentados de tamaño. Cambios degenerativos intervertebrales multisegmentarios y acuñamiento de los cuerpos vertebrales de T10 y T12.

IMPRESIÓN:
Atelectasias subsegmentarias bibasales. Ateromatosis aórtica calcificada. Cambios degenerativos intervertebrales multisegmentarios y acuñamiento de los cuerpos vertebrales de T10 y T12.